TOMOGRAFÍA COMPUTADA DE TÓRAX

DESCRIPCIÓN DE HALLAZGOS:
Vía aérea central permeable. Engrosamiento de las paredes bronquiales bilateral. No se observa imagen de condensación. Opacidades parenquimatosas en vidrio esmerilado bilaterales de predominio peribroncovascular. Nódulos pulmonares bilaterales de entre 2 y 6 mm. No se observa derrame pleural ni neumotórax. Grandes vasos mediastínicos permeables y de calibre normal. Corazón de tama;o normal. No se observa linfonodos aumentados de tamaño.

IMPRESIÓN DIAGNÓSTICA:
Engrosamiento bronquial y opacidades pulmonares en vidrio esmerilado bilaterales, que pueden ser de naturaleza inflamatoria. Nódulos pulmonares bilaterales de naturaleza indeterminada.